Tomografía computada de tórax
Antecedentes clínicos: Disnea y tos. Se dispone de Informe de examen previo que describe pequeños nódulos no mayores de 4 mm
Descripción de hallazgos: Vía aérea permeable. En el pulmón derecho se observa engrosamiento del intersticio que se caracteriza por engrosamiento difuso de paredes bronquiales y de septos interlobulillares de contorno liso, mayor en el lóbulo inferior derecho. Opacidad triangular en el segmento superior del lóbulo inferior derecho. Derrame pleural derecho leve sin evidentes engrosamientos o nódulos visibles con este estudio sin uso de contraste. En la base se visualizan contornos nodulares, sin embargo con densidad de líquido. Nódulo de 11 mm en el lóbulo inferior izquierdo, rodeado de vidrio esmerilado en la región superior (imagen 199). Aorta y arteria pulmonar de calibre conservado. Corazón normal. Linfonodos mediastínicos aumentados de tamaño de hasta 20 mm (subcarinal). Posibles adenopatías hiliares. Leve derrame pericárdico. Estructura ósea sin lesiones destructivas o infiltrativas.
Impresión: Engrosamiento intersticial pulmonar derecho compatible con linfangitis carcinomatosa. Nódulo pulmonar izquierdo indeterminado. Leve derrame pleural derecho. Adenopatías mediastínicas bilaterales.